Informe de TC de tórax

Hallazgos:
Vía aérea principal permeable. Disminución en cuantía y significativa en densidad de las opacidades peribroncovasculares en lóbulos inferiores, mayores a derecha, actualmente en vidrio esmerilado. No se observa focos de condensación. Nódulo subsólido de 4 mm de diámetro en segmento anterior del lóbulo superior derecho, sin cambios. No se identifica nódulos sospechosos. Superficies pleurales sin alteraciones. Corazón de tamaño conservado. Pericardio sin alteraciones. Electrodos epicárdicos y clips metálicos en mediastino anterior. Grandes vasos mediastínicos de trayecto conservado. El tronco arteria pulmonar mide 31 mm de diámetro. No se identifica linfonodos mediastínicos mayores de 10 mm. Esqueleto torácico sin lesiones agresivas. Alambres de esternotomía continuos.

Impresión:
Regresión significativa de las opacidades alveolares de los lóbulos inferiores. Dilatación del tronco de la arteria pulmonar